TC de tórax
Hallazgos: Tráquea y bronquios principales. Pulmones adecuadamente insuflados, no se observa condensaciones. Nódulos de 2 mm del segmento anterior del lóbulo superior derecho (imagen151) y segmento lingular (imagen 149). Enfisema centrolobulillar leve. No se observa derrame pleural ni pericárdico. No se aprecia linfonodos mediastínicos mayores de 10 mm. Grandes vasos mediastínicos de calibre y trayecto conservado. Corazón de tamaño normal. Esqueleto torácico sin lesiones infiltrativas.
Impresión: Pequeño nódulos pulmonares, de naturaleza indeterminada. Enfisema centrolobulillar leve.